Informe de TC de tórax

Hallazgos:
Se obtiene contraste de adecuado de arteria pulmonar y sus ramas hasta nivel segmentario. No se observa defecto de llene sugerente de trombo. Corazón de tamaño normal. Relación VD/VI menor a 1. Derrame pericárdico laminar. Tráquea y bronquios principales permeables. No se observan focos de condensación. Pequeñas opacidades centrolobulillares en vía esmerilado en el segmento apicoposterior de lóbulo superior izquierdo, posiblemente naturaleza inflamatorio infeccioso.

Impresión:
Sin evidencia de tromboembolía pulmonar. Derrame pericárdico laminar.